INFORME DE TC DE TÓRAX

Antecedente clínico: Obs neumonía. Elevado. Traquea y bronquios permeables, de calibre normal. Extenso foco de condensación en segmento posterioren LSD, que se extiende hacia el lóbulo inferior derecho, con áreas de vidrio esmerilado en su periferia y en el espesor de esta. Pequeña imagen de relleno alveolar en el LM. No se observa derrame pleural. Grandes vasos del mediastino de trayecto y calibre conservado. Linfonodos hiliares derechos aumentados de tamaño. Corazón de tamaño normal. No se observan lesiones óseas.

IMPRESIÓN:
Hallazgos compatibles con neumonía derecha. Sugiere controlar con radiografía de 4 semanas.